Informe de TC de tórax

Hallazgos:
Examen solo con medio de contraste en el circuito pulmonar. En estas condiciones no se observan defectos de llene en el árbol arterial pulmonar compatibles con trombos. Tronco de la arteria pulmonar de 31 mm de diámetro. Cámaras cardiacas de tamaño aumentado, con relación VD/VI < 1. Calcificación de la válvula tricúspide y de las arterias coronarias. Grandes vasos mediastínicos sin alteraciones. Ateromas parietales calcificados aorticos y del origen de los grandes vasos supraaorticos. Dilatación ectasica de la aorta ascendente de hasta 38 mm. Se observa ensanchamiento del espacio paratraqueal superior derecho, debido a desplazamiento de la arteria carótida común derecha por bocio tiroideo intratoracico, asociado a nódulo tiroideo de 20 mm parcialmente calcificado. No se observan linfonodos mediastínicos aumentados de tamaño. Superficies pleurales y pericardio sin alteraciones. Árbol traqueo-bronquial principal permeable. Pulmones adecuadamente insuflados, sin imágenes de condensación ni nódulos mayores a 3 mm. Se aprecia atelectasias subsegmentarias del segmento superior y posterior del LII. Pequeñas bandas atelectasicas subsegmenatrias bilaterales. Secuela de fractura del tercer al octavo arco costal a derecha.

Impresión diagnóstica:
Examen sin evidencias de tromboembolismo pulmonar. Cardiomegalia. Calcificación de las arterias coronarias. Dilatación ectasica de la aorta ascendente Bocio intratoracico, asociado a nodulo calcificado a derecha. Atelectasias subsegmentarias del segmento superior y posterior del LII.